Informe de TC de tórax
Descripción de hallazgos: No vía aérea central permeable. Parénquima pulmonar adecuadamente insuflado, presentando trazas de enfisema y opacidades centrolobulillares de predominio en lóbulos superiores. Opacidades hipo ventilatorias basales bilaterales. No observo derrame pleural ni pericárdico. Corazón y vasos mediastínicos de calibre y trayecto normal. No se observa lesión ósea destructiva.
Impresión diagnóstica: Enfisema leve asociado a signos de bronquiolitis respiratoria. Atelectasias basales.